TC de tórax

Descripción de hallazgos:
Tráquea y bronquios permeables, de calibre conservado. Parénquima pulmonar de estructura normal. Nódulo de 4 mm en el lobulo medio. Nódulo de 4 mm en el segmento basal posterior del lóbulo inferior izquierdo, adyacente a la superficie pleural. Granuloma calcificado en el lóbulo superior izquierdo. Pequeños nódulos calcificados en el segmento basal lateral del lóbulo inferior derecho, periféricos. Superficies pleurales normales. Grandes vasos de trayecto y calibre conservado. Placa de ateroma calcificada en la pared aórtica. Corazón de tamaño normal. Pericardio sin alteraciones. Linfonodos hiliares y mediastínicos de tamaño normal.

Impresión:
Pequeños nódulos pulmonares de naturaleza indeterminada. Pequeñas calcificaciones parenquimatosas inespecíficas en la base del hemotórax derecho. Arteriosclerosis aórtica.